Descripción de hallazgos: Aorta torácica permeable y de calibre normal en todos sus segmentos, no se observa flap de disección, hematoma intramural ni ulcera penetrante. Troncos supraaórticos, troncos celíaco, arteria mesentérica superior y arterias renales permeables en los orígenes, sin zonas de estenosis. Tronco arterial pulmonar de 30 mm, sin trombos en sus ramas principales. Corazón con dilatación de la aurícula izquierda. El origen de las arterias coronarias es normal, dominancia derecha. Stent en arteria coronaria DA. No se observa derrame pericárdico. No se observaron adenopatías, tampoco derrame pleural. Linfonodo calcificado subaórtico. Vía aérea principal permeable. Enfisema pulmonar paraseptal leve y centrolobulillar confluente. No se observa focos de condensación ni nódulos pulmonares de carácter sospechoso. Bandas atelectásicas bibasales. Sin lesiones óseas de carácter destructivo.
Impresión diagnóstica: Extenso enfisema pulmonar.